TC de tórax
Descripción de hallazgos: Árbol traqueo bronquial principal permeable. Grandes vasos mediastínicos de calibre y trayecto normal. Calcificaciones parietales aórticas. Pulmones adecuadamente insuflados sin imágenes de condensación. Nódulo pulmonar de 8 mm en el segmento apical de LSD. Nódulo pulmonar de 3 mm en segmento basal izquierdo. Nódulo de 4 mm en la língula. Pequeños nódulos pulmonares calcificados de aspecto benigno. Opacidad intersticial periférica de ambos lóbulos inferiores sin cambios respecto a examen previo. No se observa linfonodos mediastínicos aumentados de tamaño. Corazón de tamaño normal. No se observa derrame pericárdico. Tiroides aumentada de amaño.
Impresión: Nódulos pulmonares sin cambios respecto a examen previo.